HALLAZGOS: Examen técnicamente adecuado, con buena opacificación de la arteria pulmonar y sus ramas. En el lóbulo superior derecho en los lóbulos posterior y apical se identifican una masa pulmonar sólida mide aproximadamente 60 x 48 mm en sus ejes cefalocaudal y transversal respectivamente. Determina amputación de bronquios y defectos de lleno del árbol arterial pulmonar del segmento posterior del lóbulo superior derecho. Atelectasia pasiva subsegmentaria asociada. No se observan defectos de llene en el árbol arterial pulmonar compatibles con trombos. Tronco de la arteria pulmonar de 27 mm de diámetro. Cámaras cardiacas de tamaño conservado, con relación VD/VI < 1. Tráquea y bronquios principales permeables. Pequeño nódulo de 3 mm en el segmento anterior del lóbulo inferior derecho, inespecífico. Moderado enfisema paraseptal y centrolobulillar de predominio apical. Bula apical izquierda de 60 mm. No se identifica derrame pleural ni pericárdico. Corazón de tamaño normal. Linfonodos de hasta 8 mm en grupo paratraqueal derecha. Esqueleto torácico sin lesiones traumáticas ni infiltrativas.
IMPRESIÓN: Masa pulmonar del lóbulo superior derecho, que impresiona corresponder a neoplasia primaria pulmonar, asociada defectos de lleno del árbol arterial pulmonar del segmento posterior del lóbulo superior derecho. Atelectasia subsegmentaria del lóbulo superior derecho.